Hallazgos: Examen técnicamente adecuado, con buena opacificación de la aorta ascendente y descendente torácica. Aorta torácica de calibre y trayecto conservados en todos sus segmentos. No se identifican hallazgos sugerentes de disección aórtica, hematoma mural intramural aórtico ni úlceras penetrantes. Leve ateromatosis mixta aórtica y de arterias coronarias, en esta última de mayor cuantía. No se observan defectos de llene en ramas principales de la arteria pulmonar compatibles con trombos. Tronco de la arteria pulmonar de 24 mm de diámetro. Corazón aumentado de tamaño, con relación VD/VI < 1. Grandes vasos mediastínicos de calibre normal y permeables. No se observan linfonodos mediastínicos aumentados de tamaño. Resto del examen sin cambios respecto estudio previo.
Impresión diagnóstica: Examen sin hallazgos sugerentes de disección aórtica, hematoma intramural aórtico o ulcera penetrante. Leve ateromatosis aórtica y marcada ateromatosis de arterias coronarias. Resto estudio sin cambios respecto a examen previo.